HALLAZGOS: Tráquea y bronquios principales permeables. No se observan focos de consolidación. Pequeños nódulos de hasta 3 mm en el lóbulo superior (imagen 63,74 y 85). Enfisema centrolobulillar aislado. Superficie pleural y pericardio sin alteraciones. Grandes vasos mediastínicos de calibre y trayecto normales. Corazón de tamaño normal. No se observan linfonodos aumentados de tamaño. Esqueleto torácico sin evidencia de lesiones traumáticas ni infiltrativas.
IMPRESIÓN: Pequeños nódulos pulmonares derechos, inespecíficos. Enfisema pulmonar aislado.